TOMOGRAFÍA COMPUTADA DE TÓRAX

HALLAZGOS:
Aorta torácica de calibre y trayecto conservados en todos sus segmentos. La aorta ascendente mide 31 mm y su porción descendente 23 mm. El anillo valvular aórtico mide 36 mm y la unión sino infundibular 26 mm Tronco de la arteria pulmonar de 23 mm de diámetro. No se observan defectos de llene en su interior. Árbol traqueo-bronquial principal permeable. Nódulos pulmonares calcificados de 4 y 2 mm en los segmentos apical del lóbulo superior derecho y basal lateral derecho, respectivamente., benigno. Superficies pleurales y pericardio sin alteraciones. Corazón de tamaño normal. Linfonodos mediastínicos de tamaño normal, algunos de ellos calcificados. Superficies pleurales y pericardio sin alteraciones.

IMPRESIÓN:
Nódulos pulmonares calcificados.